Informe de TC de tórax

Hallazgos:
La masa pulmonar derecha retráctil persiste de similar morfología y de leve menor tamaño, su espesor máximo de 14 mm, versus 18 mm en examen previo. Persiste atelectasia del lóbulo medio. No se observa nódulos pulmonares ni focos de condensación. No se observa derrame pleural ni pericárdico. No se observa adenopatías según criterio de tamaño. Moderado enfisema pulmonar centrolobulillar y paraseptal leve. No se han agregado lesiones óseas destructivas. Grandes vasos mediastínicos permeables y de calibre normal.

Impresión diagnóstica:
Leve disminución de tamaño de la masa pulmonar derecha. Resto del examen sin hallazgos significativos.